TC DE TÓRAX
HALLAZGOS: Árbol traqueo-bronquial principal permeable. Pequeño foco de relleno alveolar en el segmento basal anteromedial del lóbulo inferior izquierdo. Atelectasia pasiva en el segmento lingular inferior. No se observan nódulos pulmonares mayores de 3 mm. Leve hidroneumotorax izquierdo. No se observa derrame pleural derecho. No identifica derrame pericárdico. Corazón de tamaño normal. Grandes vasos mediastínicos de trayecto y calibre normales. No se observan linfonodos mediastínicos mayores de 10 mm. Ascenso gástrico hacia región cervical izquierda, sin complicaciones de la anastomosis. Clip quirúrgico en el mediastino posterior a nivel de T5. El diafragma impresiona continuo, sin observar hernia diafragmática actual. Esqueleto torácico sin lesiones óseas traumáticas ni infiltrativas evidentes. Leve cantidad de enfisema de partes blandas de la pared costal izquierda que se extiende a la extremidad superior.
IMPRESIÓN: Hidroneumotorax izquierdo leve. Atelectasia pasiva en el segmento lingular inferior Foco de relleno alveolar en lóbulo inferior izquierdo. Enfisema de pared torácica izquierda.